TOMOGRAFÍA COMPUTADA DE TÓRAX
HALLAZGOS: Árbol traqueo bronquial principal permeable. Bronquiectasias cilindricas en ambos lóbulos superiores, de paredes de grosor normal. No se observa nódulos pulmonares sospechosos (los pequeños nodulos visibles en examenes previos no presentan cambios). Grandes vasos mediastínicos de trayecto y calibre normal. No se observan linfonodos mediastínicos mayores a 10 mm. Esqueleto torácico sin lesiones destructivas agudas. Cambios degenerativos de segmentos torácicos de columna.
IMPRESIÓN DIAGNÓSTICA: Sin evidencias de diseminación intratorácica de su enfermedad de base.